Tomografía computada de tórax
Hallazgos: Árbol tráqueo-bronquial principal permeable. Enfermedad pulmonar difusa, caracterizada por patrón retículo intralobulillar, engrosamiento septal, vidrio esmerillado, asociado a bronquiectasias y bronquiolectasias por tracción, lo que indica fibrosis. No se observan áreas de panalización. La distribución de dichas alteraciones no presentan un predominio en el plano axial, con discreto predominio de las bases pulmonares. Se observan pequeños focos de condensación, de distribución peribroncovasculares y subpleurales bilaterales. Opacidad nodular de contornos irregulares en segmento anterior de LSD, de 9 mm. Escaso derrame pleural izquierdo y placas de engrosamiento pleural bilaterales, algunas calcificadas. Grandes vasos mediastínicos de trayecto y calibre normal. Tronco de arteria pulmonar de 3 cm. Placas ateromatosis cálcica en arco aortico y aorta descendente. Corazón de tamaño normal. Se observan adenopatías mediastínicos aumentadas de tamaño, subcarinal de 14 mm, hiliar izquierdo de 13 mm, pretraqueal de 10 mm y algunas adenopatías calcificadas en hilio derecho.
Impresión: Enfermedad pulmonar difusa con elementos de fibrosis, sin atributos de especificidad. Focos de condensación peribroncovasculares y subpleurales. ¿Focos neumonicos organizados? ¿Neumonia bacteriana multifocal? Placas pleurales calcificadas.¿Exposición a asbesto?.